TC de tórax
Hallazgos: Adecuada opacificación de la arteria pulmonar y sus ramas. No se observan defectos de llene en el árbol arterial pulmonar compatibles con trombos. El tronco de la arteria pulmonar mide 27 mm. Cámaras cardíacas de tamaño conservado, con relación VD/VI menor a 1. Pequeña área adelgazada e hipodensa en pared lateral del VI, probablemente infarto antiguo. Grandes vasos mediastínicos de trayecto y calibre conservado. Placas ateromatosas calcificadas de pared aórtica y arteria coronaria izquierda. La aorta torácica presenta placas de pared irregular en la cara inferior del arco, no hay evidencia de úlcera penetrante, y hematoma mural, ni disección. No se observan linfonodos mediastínicos aumentados de tamaño. Superficies pleurales y pericardio sin alteraciones. Arbol tráqueo-bronquial principal permeable. No se observan imágenes de condensación ni nódulos mayores a 4 mm. Esqueleto torácico sin lesiones traumáticas ni infiltrativas evidentes en el tórax. Cuerpo metálico redondeado en el tejido subcutáneo del hemitórax derecho. Cicatriz parenquimatosa cortical del riñón derecho.
Impresión diagnóstica: Examen sin evidencias de tromboembolismo pulmonar ni patología aórtica aguda. Ateromatosis aortocoronaria. Infarto antiguo de pared lateral del VI. Cicatriz parenquimatosa cortical del riñón derecho.